Hallazgos:
Árbol tráqueo-bronquial principal permeable, con secreciones mucosas. No se observa bronquiectasias. Traqueostomía, con tubo endotraqueal con extremo distal a 25 mm de la carina. Pulmones hipoinsuflados. Elevación del hemidiafragma derecho. Se ha resuelto el compromiso alveolar bilateral descrito en tomografía previa pero han aparecido focos de relleno alveolar en el segmento posterior del lóbulo superior derecho. Atelectasias parcial de los segmentos basales del lóbulo inferior derecho. No se observa nódulos pulmonares. Pleura sin alteraciones. Corazón de tamaño normal. Pericardio sin alteraciones. Grandes vasos mediastínicos de trayecto y calibre normal. Han aparecido pequeñas adenopatías supraclaviculares izquierdas, hiliares derechas y axilares bilaterales de 11 mm y otros pequeños linfonodos mediastínicos. Catéter venoso subclavio izquierdo con extremo distal en aurícula derecha. Sonda enteral con extremo distal en estómago. Esqueleto óseo sin lesiones destructivas.

Impresión:
Focos de relleno alveolar en el lóbulo superior derecho, compatibles con compromiso infeccioso. Pequeñas adenopatías supraclavicular izquierda, axilares e hiliares derechas.